Tomografía computada de tórax

Hallazgos:
Artefactos por movimiento respiratorio. Árbol traqueobronquial principal permeable. Parénquima pulmonar sin imágenes de condensación ni nódulos sospechosos. Neumotórax derecho leve. No se aprecia derrame pleural. Corazón de tamaño normal. Pericardio sin alteraciones. Grandes vasos mediastínicos de trayecto y calibre normales. No se observa linfonodos mediastínicos aumentados de tamaño. Fractura no desplazada de los arcos costales anteriores 5, 6 y 7 derechos.

Impresión diagnóstica:
Leve neumotórax derecho. Fracturas costales derechas.